Tomografía computada de tórax
Hallazgos: Árbol tráqueo-bronquial principal permeable. Pulmones bien insuflados, se observa patrón reticular, predominando en lóbulos inferiores y de distribución periférica. Áreas de panalización en segmentos basales de lóbulos inferiores, quistes y bulas subpleurales de hasta 38 mm en estos mismos segmentos. Además se observan bronquiectasias y bronquiolectasias por tracción. Algunas opacidades nodulares en el segmento apical del LSD de hasta 6 mm. No se observa derrame pleural. Grandes vasos mediastínicos de trayecto y calibre normal. Tronco de la arteria pulmonar mide 23 mm, aorta ascendente 35 mm, aorta descendente 28 mm. Corazón de tamaño normal. Adenopatías no confluentes pretraqueales y en ventana aortopulmonar, de hasta 1 cm. Cortes de abdomen superior muestran divertículos no complicados del colon.
Impresión: Enfermedad pulmonar intersticial con fibrosis, patrón de posible UIP.